INFORME DE TC DE TÓRAX

HALLAZGOS:
Árbol traqueo-bronquial principal permeable. Pulmones adecuadamente insuflados, sin imágenes de condensación ni nódulos sospechosos. No identifico derrame pleural ni pericárdico. Corazón de tamaño normal. Grandes vasos mediastínicos de trayecto y calibre normales. No se observan linfonodos mediastínicos aumentados de tamaño. Esqueleto torácico sin lesiones de aspecto agresivo, con marcada depresión cóncava del esternón, compatible con diagnostico de derivación, con un índice de Haller de 4,5, medido a nivel del cuerpo distal. TIlt esternal de 15° respecto de la horizontal, con un ángulo con apertura hacia la derecha. Índice de simetría de 98.5%

IMPRESIÓN:
Pectus excavatum severo, según índice de Haller.